TC de tórax

Hallazgos:
Aorta torácica de calibre normal en todos sus segmentos, sin calcificación parietal en segmento ascendente. Ateromatosis cálcica en el arco y aorta descendente. Mínima calcificación en el plano valvular aórtico y región sinusal. Origen convencional de los troncos supraaórticos. Tronco arterial pulmonar dilatado, mide 32 mm. Restantes grandes vasos mediastínicos de calibre y trayecto conservados. Corazón aumentado de tamaño, dependiente de las cámaras izquierdas. No se identifica derrame pericárdico. La mínima distancia entre la pared libre del VD y el esternón es de 4 mm. No se observan adherencias del pericardio a la pared anterior del tórax. No se identifica adenopatías mediastínicas. Parénquima pulmonar visible con áreas con patrón en mosaico. No se identifica focos de condensación, nódulos sospechosos ni derrame pleural. Pequeña hernia hiatal. Esqueleto torácico sin lesiones infiltrativas.

Impresión:
Ateromatosis calcificada aórtica, no identificando calcificaciones en el segmento ascendente. Cardiomegalia. Dilatación del tronco arterial pulmonar. Parénquima pulmonar con patrón en mosaico, inespecífico. Pequeña hernia hiatal.